Informe de TC de tórax
Hallazgos: Corazón de tamaño normal. Incidentalmente se observa imagen que puede corresponder a CIA, o foramen oval permeable, a corroborar con ecocardiografía. El tronco de arteria pulmonar mide 20 y la aorta ascendente 18 mm, dentro de límites normales. No observo linfoadenopatías hiliares, ni mediastínicas. Ganglios aumentados de tamaño en ambas regiones axilares profundas, no confluentes y con diámetros que alcanza los 11 mm (a izquierda). No hay derrame pleural ni pericárdico. Pulmones adecuadamente insuflados, sin imagen de condensación. Tráquea y bronquios principales permeables. Estructura ósea conservada, sin lesiones óseas destructivas.
Impresión: Adenopatías axilares bilaterales. Imagen sospechosa de CIA, requiere estudio dirigido con ecocardiografía.